TC DE TÓRAX

DESCRIPCIÓN DE HALLAZGOS:
Aorta torácica de trayecto y calibre conservados, sus medidas son las siguientes: - Porción sinusal: 35 mm. - Unión sino-tubular: 33 mm. - Aorta ascendente: 34 mm. - Arco aórtico transverso: 29 mm. - Aorta descendente: 26 mm. Leve ateromatosis cálcica aórtica. Flap de disección en el tercio proximal de la arteria mesentérica superior, parcialmente visible en este examen, sin cambios significativos respecto al último examen disponible. Troncos arteriales supraaórticos sin alteraciones en sus porciones visibles. Tronco de la arteria pulmonar de 24 mm de diámetro. Regular cantidad de medio de contraste en la circulación arterial pulmonar. En estas condiciones no se observan defectos de llene luminales compatibles con trombos. Cámaras cardiacas de tamaño conservado, con relación VD/VI < 1. No se observan linfonodos mediastínicos aumentados de tamaño. Superficies pleurales y pericardio sin alteraciones. Árbol traqueo-bronquial principal permeable. Pulmones adecuadamente insuflados, sin imágenes de condensación ni nódulos. Imágenes lineales de aspecto cicatricial en los lóbulos superiores. Atelectasias subsegmentarias en los lóbulos inferiores. Esqueleto torácico sin alteraciones significativas.

IMPRESIÓN:
Disección de la arteria mesentérica superior, sin cambios significativos respecto a control previo. Leve ateromatosis cálcica aórtica. Imágenes de aspecto cicatricial en ambos lóbulos pulmonares superiores.